HALLAZGOS: Árbol traqueo-bronquial principal permeable. Pulmones adecuadamente insuflados. No se identifican imágenes de condensación. Pequeños nódulos pulmonares bilaterales de entre 2 y 5 mm. Los de mayor tamaño de 5 y 4 mm se localizan en el segmento lateral del lóbulo inferior derecho y en el lóbulo medio (imágenes 166 y 198) respectivamente. Los restantes nódulos se ubican en el lóbulo inferior derecho (imagen 140) y en el lóbulo superior izquierdo (imagen 101 y 125). Nódulos paracisurales bilaterales, adosados y de morfología poligonal, con el aspecto de linfonodos intrapulmonares. Finas banda atelectásica basal izquierda. No se observa derrame pleural. Mínima cantidad líquido pericárdico, que alcanza un grosor de 3 mm. Corazón de tamaño normal. Grandes vasos metálicos de calibre y trayecto conservados. Numerosas linfonodos mediastínicos menores de 10 mm. Adenopatías paracardíacas de 7 mm, subcarinales de 11 mm, hiliar derecha de 11 mm, cervicales inferiores de hasta 10 mm. Adenopatías axilares bilaterales de hasta 14 mm en su eje axial mayor. En segmentos visibles del abdomen se identifican algunas adenopatías mesentéricas de hasta 11 mm. Esqueleto torácico sin lesiones de aspecto infiltrativo ni destructiva evidentes.
IMPRESIÓN: Mínimo líquido pericárdico. Nódulos pulmonares sólidos de naturaleza indeterminada. La presencia de numerosas adenopatías axilares bilaterales, cervicales, mediastínicas y mesentéricas, hallazgos que sugieren descartar un trastorno linfoproliferativo.